INFORME DE TC DE TÓRAX
HALLAZGOS: Árbol traqueo bronquial principal permeable, con algunas secreciones en la tráquea y ambos bronquios principales. Algunas bronquiectasias cilíndricas en segmentos basales del lóbulo inferior derecho, sin cambios. Mínimo enfisema paraseptal y centrolobulillar. Opacidades centrolobulillares en vidrio esmerilado de predominio en el lóbulo inferior izquierdo No se observan imágenes de condensación. Pequeñas atelectasias subsegmentarias bibasales. No se observan nódulos sospechosos. Corazón de tamaño normal. Grandes vasos mediastínicos de trayecto y calibre conservado. Ateromatosis calcificada aortocoronaria. No se observan linfonodos mediastínicos aumentados de tamaño. Nódulo tiroideo derecho de 42 mm. Esqueleto torácico sin lesiones traumáticas ni destructivas evidentes.
IMPRESIÓN DIAGNÓSTICA: Sin evidencias de diseminación de enfermedad de base en el tórax. Nódulo tiroideo derecho. Ateromatosis calcificada aortocoronaria. Bronquiectasias en lóbulo inferior derecho. Signos de bronquiolitis celular.